INFORME DE TC DE TÓRAX
DESCRIPCIÓN DE HALLAZGOS: Tráquea y bronquios fuentes principales permeables. Tubo de traqueostomía a 5,7 cm de la carina. Pulmones hipoinsuflados. Presentan atelectasias de segmentos basales de ambos lóbulos inferiores asociado a calcificaciones. Derrame pleural derecho extenso que no sigue la posición gravitatoria. Derrame pleural izquierdo leve a moderado. Grandes vasos mediastínicos de calibre y trayecto conservado. Corazón aumentado de tamaño. Válvula mitral protésica. Linfonodos paraaórticos paratraqueal derecho y axilar derecho levemente aumentados de tamaño. Sonda nasoenteral avanzada a abdomen. Esternón con cambios post quirúrgicos y suturas de esternotomía media. Colección de pared torácica en la región mamaria derecha en relación al pectoral mayor.
IMPRESIÓN: Derrame pleural derecho extenso, loculado. Derrame pleural izquierdo moderado Atelectasias basales pulmonares. Cambios post recambio valvular mitral.